Descripción de hallazgos: Nódulo pulmonar de 5 mm en la periferia del segmento lingular superior. No han aparecido otros nódulos pulmonares. El árbol traqueobronquial principal se observa permeable. Abundantes placas calcificadas en las paredes aórticas. Arteria subclavia derecha aberrante. Escasas imágenes de enfisema paraseptal . No se observan linfonodos mediastínicos aumentados de tamaño. Cámaras cardiacas de tamaño normal.
Impresión diagnóstica: Pequeño nódulo pulmonar de naturaleza indeterminada estable en tamaño.